TOMOGRAFÍA COMPUTADA DE TÓRAX
HALLAZGOS: Árbol traqueo bronquial principal permeable. Se observan dos nódulos en vidrio esmerilado de 9 y 10 mm en el segmento antero medial del lóbulo inferior izquierdo, No se observan imágenes de condensación, derrame pleural ni neumotórax. Grandes vasos mediastínicos de calibre y trayecto normal. La aorta ascendente mide 37 mm y el tronco de la arteria pulmonar mide 28 mm. No se observa linfonodos mediastínicos aumentados de tamaño. Corazón de tamaño normal. Pericardio fino. No se observa derrame pericárdico. Puente óseo en el segmento anterior del 3er y 4to arco costal izquierdo, con deformidad de la pared torácica a este nivel.
IMPRESIÓN DIAGNÓSTICA: Nódulos en vidrio esmerilado, que puede estar en contexto inflamatorio, se sugiere controlar.